TC de tórax
Hallazgos: Tubo endotraqueal a 34mm de la carina. El pequeño foco de relleno alveolar del segmento superior del lóbulo inferior derecho se observan de menor tamaño. No se han agregado nuevos focos de condensación. Persisten las atelectasias del aspecto posterior de los segmentos basales de ambos lóbulos inferiores. Imagen aérea en relación a la base pulmonar derecha, que impresiona corresponder a parénquima pulmonar ventilado. Leve derrame pleural bilateral, que ha aumentado discretamente. Pericardio sin alteraciones. Corazón de tamaño conservado. Calcificaciones en el plano valvular aórtico. No han aparecido adenopatías mediastínicas. Grandes vasos mediastínicos de trayecto y calibre normales. Placas ateromatosas calcificadas en el arco aórtico, tronco braquiocefálico derecho y en arterias subclavias, sin cambios. Catéteres venosos derechos (2) e izquierdo, con extremos distales en vena cava superior. Sonda enteral con extremo distal avanzado al abdomen. Resto sin cambios.
Impresión: Pequeño foco de relleno alveolar en segmento superior del lóbulo inferior derecho, de menor tamaño. Persiste componente atelectásico de ambos lóbulos inferiores. Leve derrame pleural bilateral.